Informe de TC de tórax
Hallazgos: Vía aérea principal permeable. Engrosamiento difuso de la pared bronquial. No se observa focos de condensación. Leve enfisema pulmonar paraseptal. No se observa nódulos de carácter sospechoso ni derrame pleural. Grandes vasos mediastínicos de calibre conservado. Placas de ateroma calcificadas parietales aórticas y troncos supraaórticos, sin compromiso cálcico de la aorta ascendente tubular. Corazón de tamaño normal. Calcificaciones coronarias. No se observa derrame pericárdico ni adenopatías. Esqueleto sin lesiones destructivas.
Impresión: Enfisema pulmonar leve. Ateromatosis aortocoronaria.